Tomografía computada de tórax
Hallazgos: Árbol traqueo-bronquial principal permeable. No se observan imágenes de condensación. Pequeño nódulo en el segmento basal lateral del lóbulo inferior derecho de 3 mm (imagen 179), sin cambios. No han aparecido otros nódulos. Superficie pleural y pericardio sin alteraciones. Corazón de tamaño normal. Grandes vasos mediastínicos de calibre y trayecto habituales. Leve ateromatosis calcificada aortocoronaria. No se identifican linfonodos mediastínicos aumentados de tamaño. Cambios degenerativos de la columna dorsolumbar. No se identifican lesiones óseas destructivas ni infiltrativas evidentes. Hernia hiatal por deslizamiento, con ascenso del fundus gástrico hacia el tórax.
Impresión diagnóstica: Control de cáncer tiroideo sin signos de diseminación torácica. Nódulo pulmonar inferior derecho sin cambios. Hernia hiatal por deslizamiento.